TC de tórax
Hallazgos: Árbol traqueo-bronquial principal permeable. Leve engrosamiento bronquial bilateral. Pulmones, sin imágenes de condensación ni nódulos. Disminución de volumen del lóbulo medio. Quiste enfisematoso aislado en el LID. Placas pleurales no calcificadas de hasta 7 mm de grosor, distribuidas en tercio medio e inferior de ambos campos pulmonares, mas acentuadas a izquierda. Grandes vasos mediastínicos de trayecto y calibre normal. Tronco de la arteria pulmonar mide 23 mm, Aorta ascendente de 35 mm y Aorta descendente de 24 mm. Ateromatosis aortica y coronaria. Linfonodos mediastínicos de tamaño normal. Corazón de tamaño normal Cambios degenerativos de columna dorsal.
Impresión diagnóstica: Placas pleurales bilaterales compatibles con enfermedad pleural relacionada a la exposición a asbesto. Ateromatosis aortica y coronaria.